Informe de TC de tórax

Hallazgos:
Árbol traqueo-bronquial principal permeable. Leve dilatación bronquial, mayor en lóbulos inferiores. No se observa focos de condensación. Nódulos calcificados bilaterales, benignos. Pequeños nódulos sólido de 3 mm en el segmento anterior del lóbulo superior derecho (imagen 154) y otros de 2mm en segmentos basales lateral y posterior del lóbulo inferior derecho (imágenes 220 y 226 respectivamente). Opacidad nodular en vidrio esmerilado en el segmento apicoposterior de lóbulo superior izquierdo de 9 mm (imagen 62). No se observa derrame pleural. Corazón de tamaño normal. Calcificaciones en el plano valvular aórtico. Pericardio sin alteraciones. Grandes vasos mediastínicos de trayecto de calibre conservados. Placas de ateroma calcificado en vasos coronarios, aorta y troncos supraaórticos. Linfonodo paratraqueal inferior derecho algo prominente, mide 10 mm. Esqueleto torácico sin lesiones destructivas evidentes.

Impresión diagnóstica:
Nódulo en vidrio esmerilado izquierdo y otros pequeños sólidos derechos, de naturaleza indeterminada, se sugiere controlar en 3 meses. Ateromatosis cálcica coronaria, aórtica y de vasos supraaórticos